Hallazgos:
Árbol traqueo-bronquial principal permeable, persistiendo leve engrosamiento de las paredes bronquiales. Pulmones sin nódulos mayores de 5 mm. Foco condensación periférico de base pleural en el segmento basal posterior del lóbulo inferior derecho, de densidad heterogénea. Atelectasias basales posteriores en lóbulos inferiores. Superficies pleurales y pericárdica sin alteraciones. Grandes vasos mediastínicos de trayecto y calibre normales. No se observa linfonodos mediastínicos aumentados de tamaño. Linfonodos hiliares bilaterales de hasta 10 mm, inespecíficos, sin variaciones. Esqueleto torácico sin lesiones infiltrativas evidentes. Elementos de osteosíntesis claviculares derechos. Persisten sin cambios el aumento de tamaño tiroideo y los nódulos hipodensos bilaterales, ya descritos.

Impresión:
Pequeño foco de condensación periférico del lóbulo inferior derecho, que puede ser de origen inflamatorio o corresponder a secuela de infarto pulmonar. Resto del examen sin variaciones significativas.